TC DE TÓRAX
HALLAZGOS: Vía aérea central permeable . Engrosamiento de las paredes bronquiales bilateral, especialmente en los lóbulos inferiores. Fenómenos de impactación mucosa de la vía aérea distal. Bronquiectasias quísticas aisladas en el lóbulo inferior izquierdo, especialmente en el segmento basal anteromedial. No se observa focos de condensación ni derrame pleural. Grandes vasos mediastínicos permeables, con calcificaciones parietales. Corazón de tamaño normal. Linfonodo paratraqueal superior izquierdo de 10 mm en el eje menor (imagen 22). Secuelas de fracturas costales derechas. Esqueleto sin lesiones destructivas. Hernias diafragmáticas posteriores bilaterales, con contenido adiposo. Pequeños quistes renales bilaterales.
IMPRESIÓN DIAGNÓSTICA: Bronquiectasias en lóbulo inferior izquierdo. Adenopatía paratraqueal superior izquierda, inespecífica. Ateromatosis aórtica y de troncos supraaórticos.